INFORME DE TC DE TÓRAX

HALLAZGOS:
Árbol tráqueo-bronquial principal permeable. Grandes vasos mediastínicos de trayecto y calibre normal. Aorta ascendente de 25 mm de diámetro. Aorta descendente de 22 mm de diámetro. Tronco arteria pulmonar de 23 de diámetro. Pulmones bien insuflados, sin imágenes de condensación. Se mantiene opacidad nodular subpleural sólida, de 2 mm basal derecho, visto en estudio anterior. No se observa derrame pleural. No se observan linfonodos mediastínicos aumentados de tamaño. Corazón de tamaño normal.

IMPRESIÓN DIAGNÓSTICA:
Sin hallazgos sugerentes de diseminación secundaria en el tórax.